Tomografía computada de tórax

Hallazgos:
Vía aérea principal permeable. No se identifican imágenes de condensación ni nódulos pulmonares mayores de 3 mm. Granuloma calcificado de 3 mm en el segmento posterior del lóbulo superior derecho, otro más pequeño en el segmento lateral del lóbulo medio. No se observan adenopatías hiliares ni mediastínicas. Aorta torácica y arteria pulmonar de calibre conservado. Ateromatosis cálcica de la aorta descendente y vasos supraaórticos. Corazón tamaño normal, ateromatosis cálcica de las arterias coronarias. No se identifican lesiones óseas traumáticas ni destructivas en esqueleto torácico. Tenues nódulos tiroideos, menores de 10 mm.

Impresión:
Examen sin evidencias de diseminación torácica. Aterosclerosis aórtica y coronaria.